Tomografía computada de tórax
Descripción de hallazgos: Árbol tráqueo-bronquial principal permeable. Pulmones bien insuflados. En el lóbulo inferior izquierdo se observa múltiples focos con densidad en vidrio esmerilado, compatibles con áreas de contusión pulmonar. Atelectasias subsegmentarias bibasales. Imagen de aspecto quístico de aproximadamente 8 mm subpleural en el aspecto dorsal del lóbulo inferior izquierdo. No se observa derrame pleural. Dilatación de aspecto aneurismático de la aorta torácica, distal a la raíz de la arteria subclavia izquierda, donde presenta un diámetro de hasta 42 mm. Resto de grandes vasos mediastínicos de trayecto y calibre normal. Placas de ateroma aórticas, algunas calcificadas. No se observa linfonodos mediastínicos aumentados de tamaño. Corazón de tamaño normal. Fracturas desde el séptimo al duodécimo arco costal posterior izquierdo.
Impresión: Fracturas costales izquierdas asociadas a focos de vidrio esmerilado del lóbulo inferior izquierdo y a una pequeña imagen quística subpleural, posiblemente en contexto de contusión pulmonar. Dilatación de aspecto aneurismático de la aorta descendente. Ateromatosis cálcica de la aorta.